Informe de TC de tórax

Descripción de hallazgos:
Tráquea y bronquios principales permeables. Estructuras vasculares mediastínicas de trayecto y calibre normales. Escasas placas calcificadas en las paredes aórticas. No se observa linfonodos mediastínicos aumentada de tamaño. Discreto aumento de tamaño del corazón a expensas de cámaras izquierdas. Puentes coronarios. No se observan nódulos pulmonares. Finas densidades lineales de aspecto residual en segmento basal de ambos lóbulos inferiores y segmento anterior del LSI. Superficie pleural lisa. DAI en región pectoral izquierda con electrodo en VD. Asas de alambre de esternotomia.

Impresión:
Sin evidencia de diseminación intratorácica de su enfermedad de base.